Informe de TC de tórax
Descripción de hallazgos: Árbol tráqueo-bronquial principal permeable. Grandes vasos mediastínicos de trayecto y calibre normal. Pulmones bien insuflados, sin sombras de condensación. Nódulo pulmonar periférico en el segmento basal lateral del lobulo derecho, de 8 mm. Nódulo pulmonar plano, adosado a la cisura menor en el lobulo medio derecho, de 6 mm. No se observa derrame pleural. No se observa linfonodos mediastínicos aumentados de tamaño. Corazón de tamaño normal. Ateromatosis calcica de la aorta, de sus troncos principales y arterias coronarias
Impresión diagnóstica: Nódulo pulmonar derecho de aspecto indeterminado. Nódulo plano adosado a la cisura de aspecto benigno. Ateromatosis calcica de la aorta y arterias coronarias.